Antecedentes clínicos: Miomas en ecografía ginecológica.
Hallazgos: Tráquea y bronquios permeables. No se observan focos de condensación. Nódulo de 4 mm en el lóbulo inferior derecho (imagen 203). No se observa derrame pleural. Aorta y arteria pulmonar de calibre conservado. Corazón de tamaño normal. No se observan adenopatías mediastínicas o hiliares. Estructura ósea sin lesiones destructivas o infiltrativas. Prótesis mamarias bilaterales sin signos de complicación.
Impresión: Pequeño nódulo pulmonar derecho inespecífico.